TC de tórax

Hallazgos:
Árbol traqueo-bronquial principal permeable. Engrosamiento bronquial difuso. Pulmones adecuadamente insuflados, sin imágenes de condensación ni nódulos pulmonares mayores 5 mm de diámetro. Linfonodo intrapulmonar en el lóbulo medio de aproximadamente 10 mm de diámetro (imagen de 188) Leve retículo subpleural bilateral en ambos lóbulos inferiores. No se identifica derrame pleural. Pericardio sin alteraciones. Corazón de tamaño normal. Grandes vasos mediastínicos de trayecto y calibre normales. Tronco de la arteria pulmonar mide 24 mm de diámetro. No se observan linfonodos mediastínicos aumentados de tamaño. Esqueleto torácico sin lesiones traumáticas ni destructivas. Pequeño nódulo tiroideo y hipo denso de 8 mm en el lóbulo derecho.

Impresión:
Leve retículo subpleural bilateral en ambos lóbulos inferiores. Pequeño nódulo tiroideo en el lóbulo derecho.